Descripción de hallazgos:
Adecuado contraste de la arteria pulmonar y sus ramas, no se observa defectos de llene sugerentes de trombos. Tronco arterial pulmonar de calibre normal. Corazón de tamaño normal, no se observa derrame pericárdico. Calcificaciones parietales aórticas. Pequeña adenopatía subaórtica de 10 mm. Pequeña hernia hiatal por deslizamiento. No se observa derrame pleural. Superficie pleural lisa. Vía aérea principal permeable. No se observa focos de condensación ni nódulos pulmonares sospechosos. Tenue engrosamiento septal liso pulmonar bilateral de predominio en lóbulos superiores. Esqueleto torácico sin lesiones infiltrativas. Incurvación escoliótica de columna dorsolumbar de convexidad izquierda.

Impresión:
Sin evidencias de tromboembolismo pulmonar. Adenopatía subaórtica, inespecífica. Ateromatosis aórtica. Pequeña hernia hiatal. Signos de congestión pulmonar leve.